TOMOGRAFÍA COMPUTADA DE TÓRAX
HALLAZGOS: Artefacto de movimiento respiratorio, especialmente hacia las bases. Vía aérea principal permeable. No se observa focos de condensación. Estabilidad de tamaño y número de los nódulos pulmonares bilaterales, siendo el mayor de 8 mm en el segmento basal anterior del lóbulo inferior derecho. Trazas de enfisema centroacinar. No se observa derrame pleural. Grandes vasos mediastínicos permeables y de calibre conservado. Placas de ateroma parcialmente calcificadas aórticas y en troncos supraaórticos, algunas hipodensas de superficie irregular en el arco. Corazón de tamaño conservado. No se observa derrame pericárdico. Calcificaciones coronarias. Muy pequeña hernia hiatal por deslizamiento. No se observa adenopatías. Catéter de quimioterapia, con extremo distal en vena cava superior. No se observa lesiones óseas destructivas. Secuelas de fractura del tercer arco costal anterior izquierdo.
IMPRESIÓN: Nódulos pulmonares bilaterales estables. Enfisema pulmonar. Ateromatosis aortocoronaria.